TC de tórax

Hallazgos:
Vía aérea central permeable. Disminución de volumen y alteración difusa de arquitectura pulmonar caracterizada por numerosas bronquiectasias por tracción, extensa panalización y opacidades reticulares de predominio basal bilateral, de similar extensión. Comparativamente con estudio previo se observa aumento de las opacidades en vidrio esmerilado y también se han agregado imágenes de condensación y relleno alveolar en el lóbulo inferior derecho, particularmente en el segmento superior y a nivel de la bifurcación de los segmentos basales del LID. La lesión cavitada de pared engrosada y contorno mamelonado del lóbulo superior izquierdo ha aumentado levemente de tamaño. Esta lesión contacta ampliamente la pleura hacia posterolateral, presenta extensión transcisural al segmento superior del lóbulo inferior e impresiona comunicarse con el lumen de algunos bronquios del segmento apicoposterior del LSI. Los componentes mayoritariamente sólidos que se observaban en el segmento superior del lóbulo inferior izquierdo y en la língula, actualmente presentan mayor excavación y también se encuentran comunicados con el lumen bronquial de sus respectivos segmentos. Tronco de arteria pulmonar mide 31 mm. Corazón de tamaño global conservado. Stents y calcificación acentuada en arterias coronarias. Algunas calcificaciones en el plano valvular aórtico y en uno de los músculos papilares. Adenopatías hiliares bilaterales y mediastínicas paratraqueales, prevasculares y subcarinales. Las adenopatías paratraqueales derechas han aumentado de tamaño, alcanzando los 14 mm. La adenopatía de mayor tamaño se ubica en hilio derecho en situación paraaórtica y mide hasta 16 mm. Ateromatosis calcificada de la aorta y de troncos supraaórticos. Leve a moderado engrosamiento pleural izquierdo, que parece haber aumentado. No se observa derrame pleural. Pericardio sin derrame significativo. Esqueleto torácico sin lesiones destructivas evidentes.

Impresión:
Extensa lesión pulmonar izquierda excavada que ha aumentado de tamaño con respecto a exámenes previos. Considerar además de infección crónica por TBC, descartar neoplasia. Enfermedad pulmonar difusa fibrosante, con patrón de UIP. Al comparar con estudio previo relativamente reciente (marzo de 2020), se han agregado imágenes de relleno alveolar y condensación en el LID, que sugieren un proceso inflamatorio infeccioso sobreagregado. Parece menos probable exacerbación de su enfermedad de base. Aumento del engrosamiento pleural izquierdo. Enfermedad de vasos coronarios. Ateromatosis aórtica y de vasos supraaórticos. Leve aumento del tamaño de algunas adenopatías mediastínicas e hiliares.